Informe de TC de tórax
Descripción de hallazgos: Arbol tráqueo bronquial principal permeable. Pequeños nódulos calcificados menores de 2 mm. en el lóbulo superior derecho, sin cambios con respecto a examen previo. No se observan imágenes de condensación. No se observa derrame pleural ni neumotórax. No se observa linfonodos mediastínicos aumentados de tamaño. Grandes vasos mediastínicos de calibre normal, la aorta ascendente mide 28 mm. y el tronco de la arteria pulmonar mide 25 mm. Catéter y reservorio de quimioterapia subclavio izquierdo con extremo en vena cava superior. Esqueleto óseo torácico sin lesiones significativas.
Impresión diagnóstica: Examen sin hallazgos de diseminación intratorácica.